TOMOGRAFÍA COMPUTADA DE TÓRAX
HALLAZGOS: Tráquea y bronquios principales permeables. En el parénquima no se observan nódulos, focos de condensación ni signos de enfermedad intersticial. Grandes vasos de configuración y calibre normal. Corazón de tamñao normal. Linfonodos hiliares y mediastinicos de estructura y tamaño conservado. Aumento de volumen tiroideo.
IMPRESIÓN DIAGNÓSTICA: Examen sin hallazgos patológicos definidos. Bocio como hallazgo incidental.